Tomografía computada de tórax

Hallazgos:
Sospecha de neumonía Covid, DD 1500, descartar tromboembolismo pulmonar. Hallazgos. Adecuado contraste de la arteria pulmonar y sus ramas, no se observan defectos de llenado que sugieran trombos. Tronco arterial pulmonar de calibre normal. Corazón de tamaño aumentado, por dilatación del VD. Mínima cantidad líquido pericárdico. Aorta torácica permeable y de calibre normal. Linfonodos hiliares derechos de hasta 14 mm. Líquido pleural laminar bilateral. No se observa neumotórax. Vía aérea principal permeable. Discreto engrosamiento de las paredes bronquiales. Compromiso pulmonar bilateral caracterizado por condensaciones y vidrio esmerilado periféricos, varios de morfología en banda, en el lóbulo superior derecho algunos presentan signo del halo reverso. Sin lesiones óseas de carácter agresivo.

Impresión diagnóstica:
Sin evidencias de tromboembolismo pulmonar. Neumonía multifocal, con caracteres sugerentes de Covid 19. Leve dilatación ventricular izquierda. Derrame pleural y pericárdico laminar. Adenopatías hiliares derechas.